Informe de TC de tórax
Hallazgos: Árbol tráqueo-bronquial principal permeable. Grandes vasos mediastínicos de trayecto y calibre normal. Pulmones bien insuflados, sin imágenes de condensación. En ambos ápices pulmonares se observan leves atelectasicas retractiles, compatibles con cambios cicatriciales. Banda atelectasica basal izquierda. No se observan nódulos mayores de 3 mm. No se observa derrame pleural. No se observa linfonodos mediastínicos aumentados de tamaño. Corazón de tamaño normal.
Impresión: Sin hallazgos sugerentes de TBC. Leves cambios fibrosos apicales.